Informe de TC de tórax

Descripción de hallazgos:
Derrame pleural laminar bilateral discretamente mayor a derecha. El árbol tráqueo bronquial se observa permeable. Se observa una discreta disminución de calibre de la tráquea proximal, con aparente pérdida de la integridad de un cartílago a traqueal a ese nivel ¿secuela de traqueotomía?. Opacidades periféricas subpleurales en ambos lóbulos inferiores posiblemente por fenómenos hipoventilatorio. Algunas tenues áreas de atenuación en vidrio esmerilado en el segmento ápico posterior del lóbulo superior izquierdo ¿aspiración?. Las estructuras vasculares mediastínicas no presentan alteraciones. No se observa linfonodos mediastínicos aumentados de tamaño. Cámaras cardíacas de tamaño normal. Fracturas costales en el arco anterior de varias costillas a derecha. Escasas burbujas de gas en la pared torácica derecha. No se observa neumotórax.